Hallazgos: Árbol traqueo-bronquial principal permeable. No se observa focos de condensación ni nódulos sospechosos. No se observa derrame pleural ni pericárdico. Corazón de tamaño normal. Grandes vasos mediastínicos de configuración normal. No se observa linfonodos mediastínicos aumentados de tamaño. Hemangioma en cuerpo vertebral de T6. Esqueleto torácico sin lesiones traumáticas ni destructivas. IMPRESIION RADIOLÓGICA: Examen dentro de límites normales.